Tomografía computada de tórax

Hallazgos:
Árbol tráqueo-bronquial principal permeable. Grandes vasos mediastínicos de trayecto y calibre normal. Ateromatosis cálcica aórtica. Atelectasia del segmento lingular y anterior del LSI, con agrupamiento de bronquiectasias quísticas. Tenues focos de condensación subsegmentarios en el segmento posterior de lóbulo inferior izquierdo. Nódulos centrolobulillares en el segmento superior del lóbulo inferior izquierdo. Nódulos de 2 y 3 mm en el segmento apical del lóbulo superior derecho. Nódulo de 2 mm en el segmento posterior del lóbulo superior derecho. Nódulo de 2 mm en el segmento superior del lóbulo inferior derecho. No se observa derrame pleural. No se observa linfonodos mediastínicos aumentados de tamaño. Aorta ascendente de 35 mm y la descendente de 23 mm. La arteria pulmonar principal mide 21 mm Placas calcificadas en la pared aórtica. Corazón de tamaño normal.

Impresión:
· Atelectasia del segmento lingular y anterior del LSI, asociada a bronquiectasias quísticas. · Tenue focos de condensación asociado a nódulos centrolobulillares en el LII de aspecto infeccioso. · Pequeños nódulos pulmonares de naturaleza indeterminada. · Aterosclerosis aórtica.